Tomografía computada de tórax
Descripción de hallazgos: Aorta con adecuado contraste, se observa en todas sus porciones torácicas de buen calibre y permeable. No se observan flaps de disección ni saliente de perfil. Se logra adecuado contraste a nivel de arteria pulmonar y ramas segmentarias. No se observan defectos de llene sugerentes de trombos. Arteria pulmonar a nivel de la bifurcación de calibre normal. Cardiomegalia con de predominio izquierdo, sin desviación de septo y con relación VD/VI menor a 1. Árbol tráqueo-bronquial principal permeable. Grandes vasos mediastínicos de trayecto y calibre normal. Pulmones bien insuflados, sin imágenes de condensación ni nódulos. Fenómenos hipoventilatorios bibasales con atelectasias subsegmentarias. Enfisema paraseptal y bulas subplurales e de predominio en lóbulos superiores. No se observa derrame pleural. No se observa linfonodos mediastínicos aumentados de tamaño. En cortes altos de abdomen se observa signos de daño hepático crónico y lesión quística pancreática de cuerpo de aspecto no agresivo de 7 mm
Impresión diagnóstica: No hay evidencia de disección aortica ni tromboembolismo pulmonar. Enfisema paraseptal y bulas subpleurales de predominio en lóbulos superiores. Fenómenos hipoventilatorios bibasales. Signos de daño hepático crónico. Lesión quística pancreática en cuerpo de aspecto no agresivo.